INFORME DE TC DE TÓRAX

HALLAZGOS:
Extenso derrame pleural izquierdo con discreta desviación del mediastino hacia la derecha y atelectasia pasiva de la casi totalidad del pulmón de este lado. Con medio de contraste se observa aumento de grosor nodular de la pleura parietal. En el espesor del pulmón colapsado se observa además una imagen nodular hipodensa de aproximadamente 16 mm en el lóbulo inferior y también una extensa área de baja atenuación en el lóbulo superior. El árbol bronquial principal se observa permeable. El pulmón derecho no presenta alteraciones. Las estructuras vasculares mediastínicas no presentan alteraciones. El engrosamiento pleural también se extiende hacia la pleura mediastínica.

IMPRESIÓN DIAGNÓSTICA:
Derrame pleural masivo. Las imágenes de engrosamiento pleural son compatibles con enfermedad metastásica. Imágenes hipodensas en el espesor del parénquima pulmonar cuya naturaleza no es posible precisar.